TC de tórax

Descripción de hallazgos:
Opaciades lineales irregulares y en vidrio esmerilado de distribución tanto peribroncovascular como periferica y predominio basal asociado a quistes aislados y lobulos hiperlucidos que sugieren atrapamiento aereo, en relacion a estudio previo dicha alteracion difusa permanece estable. Nodulos pulmonares en el segmento apical del lóbulo superior derecho (imagen 27) y basal lateral del lóbulo inferior derecho (imagen 91) sin cambios en relación a control previo. Atelectasia parcial del segmento medial del lóbulo medio y língula. Arbol traqueobronquial principal permeable Cardiomegalia con aumento de ventrículo derecho asociado a aumento del diámetro del tronco de la arteria pulmonar de 34 mm, sin cambios Placas de ateroma en aorta, ramas principales y arterias coronarias. Cambios por cirugía de revascularización coronaria. Linfonodos mediastínicos disminuidos de tamaño en relación al control previo, no sobrepasando los 11 mm. Las imágenes del abdomen superior muestran calcificación de pared vesicular. Tiroides aumentada de tamaño.

Impresión diagnóstica:
Enfermedad pulmonar intersticial fibrosa con patrón sugerente de neumonia insterticial por hipersensibilidad, morfológicamente estable respecto a agosto 2014. Nódulos pulmonares sin cambios en relación a control previo. Cardiomegalia con algunos signos de hipertensión pulmonar Cardiopatia coronaria operada. Vesicula en porcelana. Bocio.